TOMOGRAFÍA COMPUTADA DE TÓRAX
HALLAZGOS: Árbol tráqueo-bronquial principal permeable. Grandes vasos mediastínicos de trayecto y calibre normal. El tronco de la arteria pulmonar mide 23 mm, la aorta ascendente 36 mm y la descendente 28 mm. Pulmones bien insuflados, sin imágenes de condensación. Se observa un nódulo pulmonar sólido, de 7 mm, con cola pleural y enfisema adyacente asociado, en el segmento anterior del LSD. Nódulo sólido de 4 mm en el segmento lateral del LID. No se observa derrame pleural ni pericardico. No se observa linfonodos mediastínicos mayores a 10 mm. Corazón de tamaño normal. Placas ateromatosas calcificadas en aorta y coronarias. Esqueleto óseo sin alteraciones.
IMPRESIÓN DIAGNÓSTICA: Nódulo pulmonar LSD que por su aspecto plantea el diagnóstico diferencial entre una lesión neoplásica y cicatricial. Se sugiere seguimiento estricto o bien correlación histológica. Nódulo pulmonar LID de naturaleza indeterminada. Ateromatosis aortica y coronaria.